TC de tórax

Descripción de hallazgos:
Ambas arterias iliacas comunes, internas y externas se encuentran permeables aunque disminuidas de calibre por placas concéntricas bilaterales. A derecha la femoral común, superficial y profunda se encuentran permeables aunque disminuidas de calibre. A izquierda existe oclusión de la femoral común desde su origen hasta la bifurcación en superficial y profunda donde se observa reperfusión por colaterales. Troncos supraaórticos, tronco celiaco, arteria mesentérica superior y ambas arterias renales son de calibre y trayecto conservado, permeables. El by pass subclavio bifemoral se encuentra ocluido desde su origen al igual que el by pass fémoro-femoral. Arteria pulmonar y ramas principales de calibre conservado, permeables. Trombo parcialmente oclusivo desde el tronco venoso braquiocefálico izquierdo que se extiende por toda la vena cava superior. Vena cava inferior colapsada con la presencia de un filtro cava a la altura de la vena renal derecha. la vena cava inferior suprarrenal muestra un defecto de llene sugerente de trombo. Marcada distensión del estómago y asas de intestino delgado con un brusco cambio de calibre en la línea media a nivel del promontorio donde se observan asas de delgado colapsadas al igual que las del colon. No se observa líquido libre. Nodulo pulmonar de 7 mm en el segmento basal lateral del LID.

Impresión:
Marcada dilatación de estómago y asas de intestino delgado con cambio brusco de calibre en linea media de hemiabdomen inferior, sugerente de obstrucción mecánica. Angiotac de aorta que muestra oclusión de la aorta infrarrenal. Oclusión de la femoral común hasta su bifurcación. Oclusión del by pass subclavio-bifemoral desde su origen. Trombo parcialmente oclusivo del tronco venoso braquiocefalico y vena cava superior. Trombosis de aspecto antiguo de la vena cava inferior. Nodulo pulmonar derecho.